TC de tórax
Hallazgos: Árbol traqueo-bronquial principal permeable. Pulmones adecuadamente insuflados. Derrame pleural bilateral laminar con pequeñas condensaciones atelectásicas basales. Pericardio sin alteraciones. Corazón de tamaño normal. Grandes vasos mediastínicos de trayecto normales. Tronco de la arteria pulmonar mide 32 mm. Escasas calcificaciones parietales en el arco aórtico. No se observan linfonodos mediastínicos aumentados de tamaño. Esqueleto torácico sin lesiones. Catéter venoso con extremo distal en vena cava superior.
Impresión: Derrame pleural laminar bilateral.